INFORME DE TC DE TÓRAX
HALLAZGOS: Árbol tráqueo-bronquial principal permeable. Cambios post-quirúrgicos de lobectomía superior izquierda y clips quirúrgicos hiliares izquierdos. Pulmones sin imágenes de condensación. Pequeños nódulos y opacidades nodulares pulmonares en el LID de hasta 4 mm (imagen 184), sin variaciones. Atelectasia parcial del lóbulo medio. Atelectasias subsegmentarias apicales derechas. Persiste sin cambios el tenue mosaico bilateral. Superficie pleural sin alteraciones. Corazón de tamaño normal. Mínimo derrame pericárdico, sin cambios. Grandes vasos mediastínicos de calibre y trayecto normales. Calcificaciones parietales aórticas. No se observa linfonodos mediastínicos aumentados de tamaño. Aumento difuso del tamaño tiroideo, sin variaciones. Esqueleto torácico sin lesiones traumáticas ni infiltrativas evidentes. Pequeña hernia hiatal por deslizamiento.
IMPRESIÓN: Nódulos pulmonares derechos, inespecíficos y sin cambios. Resto del examen sin variaciones significativas.